Tomografía computada de tórax

Hallazgos:
Tráquea permeable. Bronquio intermedio derecho englobado y obliterado por una masa ovalada, con algunos márgenes irregulares en el segmentos superior y basal medial del LID. Engloba arteria interlobar y ramas segmentarias disminuyendo significativamente su calibre. Mide 49 x 42 x 50 mm. Múltiples nódulos bilaterales algunos rodeados por un área con atenuación en vidrio esmerilado. Enfisema paraseptal y centrolobulillar. Opacidades reticulares de predominio periférico con algunas áreas de panalización. Foco de relleno alveolar basal posterior derecho. No se observa derrame pleural. Aorta torácica de calibre normal, tortuosa, con placas ateromatosas parietales. Las placas a nivel del arco aórtico son irregulares y miden hasta 14 mm. Adenopatías subcarinales de hasta 32 mm. Corazón de tamaño normal. Cambios degenerativos en columna dorsal.

Impresión:
Masa parahiliar derecha de aspecto neoplásico Múltiples nódulos bilaterales compatibles con implantes secundarios. Foco de relleno alveolar basal derecho Adenopatías mediastínicas. Enfisema paraseptal y centrolobulillar. Enfermedad pulmonar difusa con elementos de fibrosis. Ateromatosis aórtica con placas de alto riesgo a nivel del arco aórtico y aorta descendente. Cambios degenerativos en columna dorsal.